INFORME DE TC DE TÓRAX
HALLAZGOS: Árbol tráqueo-bronquial principal permeable. Grandes vasos mediastínicos de trayecto y calibre normal. Placas ateromatosas calcificadas. Se identifica varios nódulos pulmonares bilaterales (al menos 20), el mayor de ellos de aproximadamente 7 mm en el lobulo superior derecho. Los restantes en general no sobrepasan los 2 a 3 mm. Enfisema pulmonar centrolobulillar. No se observa derrame pleural. No se observa linfonodos mediastínicos aumentados de tamaño. Corazón de tamaño normal.
IMPRESIÓN: Nódulos pulmonares bilaterales, probablemente metastasis. Enfisema pulmonar. Ateromatosis calcica.